Tomografía computada de tórax
Descripción de hallazgos: Incontables nódulos y masas pulmonares sólidas de distribución al azar bilaterales, que varían de tamaño entre 1 y 32 mm. Destaca un nódulo mixto en el segmento apical del lóbulo superior izquierdo de 34 mm aproximadamente. Algunas áreas en vidrio esmerilado peribroncovasculares y adyacentes a algunos nódulos, especialmente en las regiones centrales. Mínimo enfisema centrolobulillar en lóbulos superiores. No se observa derrame pleural. Vía aérea principal permeable, sin embargo existe significativa disminución de calibre de los bronquios lobares y segmentarios bilaterales, mayor en el lóbulo inferior derecho, dada por extensas adenopatías mediastínicas e hiliares, que se disponen en conglomerados, alcanzando el de mayor tamaño 10,6 x 6 cm en la región hiliar derecha y subcarinal. Severa disminución de calibre de la vena cava superior secundaria a las adenopatías previamente descritas. Nódulo heterogéneo en relación al lóbulo tiroideo derecho de 36 mm. Esqueleto torácico sin lesiones destructivas.
Impresión: Nódulos pulmonares bilaterales compatibles con implantes secundarios. Extensas adenopatías mediastínicas e hiliares bilaterales de aspecto secundario, asociadas a disminución de calibre de la vía aérea y de la vena cava superior.